TC de tórax

Hallazgos:
Vía aérea principal permeable. No se observa focos de condensación. Enfisema paraseptal y centrolobulillar de predominio en lóbulos superiores, sin cambios respecto a examen previo. Nódulos sólidos pulmonares bilaterales, el de mayor tamaño de 4 mm en el segmento anterior del lóbulo superior derecho , de igual tamaño respecto a estudio previo. Opacidades nodulares parcialmente calcificadas basales izquierdas, asociada a fenómenos atelectásicos en el lóbulo inferior, de aspecto cicatricial, sin cambios respecto a examen previo. No se observa derrame pleural. Grandes vasos mediastínicos de calibre conservado. Ateromatosis parietales aórticas y en tronco supraaórticos. Corazón de tamaño normal. Generador de marcapasos en pared torácica anterior izquierda, con electrodos en aurícula y ventrículos derechos. Linfonodos mediastínicos de tamaño normal. Esqueleto torácico sin lesiones infiltrativas. Nódulo hipodenso tiroídeo izquierdo de 12 mm, sin cambios. Pequeña hernia hiatal por deslizamiento. Nódulo suprarrenal derecho de 18 mm, sin cambios.

Impresión:
Nódulos pulmonares estables por más de dos años. Enfisema pulmonar. Ateromatosis cálcica aórtica y de troncos supraaórticos. Nódulo tiroídeo izquierdo.